TC DE TÓRAX

HALLAZGOS:
Árbol traqueo-bronquial principal permeable. Los nódulos pulmonares previamente descritos, en LSD (imagen 52 y 70) y del LM (imagen 78), se encuentran estables en tamaño. Otro nódulo en la língula poligonal de 6 mm (imagen 88), con el aspecto de linfonodo intrapulmonar. Opacidades reticulares bibasales, periféricas, sin cambios. Superficies pleurales y pericardio sin alteraciones. Corazón y grandes vasos mediastínicos sin variaciones. Linfonodos mediastínicos de tamaño normal. Esqueleto torácico sin lesiones traumáticas ni infiltrativas evidentes.

IMPRESIÓN:
Estabilidad en tamaño de nódulos pulmonares derechos. Resto sin cambios significativos.